Informe de TC de tórax
Hallazgos: Árbol tráqueo-bronquial principal permeable. Pulmones bien insuflados, sin imágenes de condensación. Numerosos nódulos y opacidades nodulares bilaterales que miden entre 4 y 14 mm, algunos de los cuales se disponen alrededor de los vasos y bronquios, así como también en las cisuras. Estos últimos pueden corresponder a adenopatías intrapulmonares. No se observa derrame pleural. Grandes vasos mediastínicos de trayecto y calibre normal. Corazón de tamaño normal, sin derrame pericárdico. Adenopatías de 16 mm prevascular izquierda. Adenopatía hiliar derecha. Mastectomía izquierda y prótesis mamaria derecha. Lesiones óseas líticas y escleróticas en esternón, cuerpos vertebrales y escápula izquierda compatibles con implantes secundarios. Mastectomía izquierda. Prótesis mamaria derecha.
Impresión diagnóstica: Nódulos pulmonares bilaterales que impresionan corresponder a enfermedad metastásica. Adenopatía mediastínica e hiliar derecha. Implantes óseos secundarios.